TC DE TÓRAX
HALLAZGOS: Aorta torácica de calibre y trayecto conservados en todos sus segmentos. No se observa flap de disección, hematoma intramural ni úlceras penetrantes. Tronco de la arteria pulmonar de calibre normal, mide 25 mm de diámetro. Corazón de tamaño normal. No se observa linfonodos mediastínicos mayores de 10 mm. Superficies pleurales y pericardio sin alteraciones. Árbol traqueo-bronquial principal permeable. Leve enfisema paraseptal y centrolobulillar en lóbulos superiores. No se observa imágenes de condensación ni nódulos sospechosos. Pequeño nódulo calcificado adyacente a la cisura menor (imagen 125). Atelectasias subsegmentarias basales derechas. Esqueleto torácico sin lesiones destructivas. 9 de quistes corticales renales izquierdos.
IMPRESIÓN: AngioTC de aorta torácica sin hallazgos de significado patológico. Enfisema pulmonar.